TC de tórax
Descripción de hallazgos: Árbol traqueo-bronquial principal permeable. No se observa foco de condensación ni nódulos sospechosos. No se identifica derrame pleural ni pericárdico. Corazón de tamaño normal. Grandes vasos mediastínicos de calibre conservado. No se observan linfonodos mediastínicos mayores de 10 mm. En el esqueleto torácico no observan lesiones óseas destructivas. Pequeño defecto diafragmático posterior izquierdo con contenido adiposo.
Impresión diagnóstica: Sin hallazgos de significado patológico.